Descripción de hallazgos: Catéter para quimioterapia con su extremo distal en vena cava superior. Arbol tráqueo bronquial principal permeable. Aorta y grandes vasos mediastinicos de trayecto y calibre conservado. No se observan linfonodos mediastínicos aumentados de tamaño. No han aparecido nódulos pulmonares. No se observa derrame pleural. Corazón de tamaño normal. No se observa derrame pericárdico.
Impresión diagnóstica: Examen sin hallazgos sugerentes de diseminación intratoracica de su enfermedad de base.